TC de tórax

Hallazgos:
Cánula de traqueostomía con extremo a 52 mm de la carina. Tubos de drenaje en espacio pleural, sin cambios significativos de posición a derecha. El tubo izquierdo presenta su extremo distal hacia el aspecto lateral en cisura mayor. El neumotórax ha aumentado levemente a derecha y ha vuelto a ser visible a izquierda, siendo leve bilateralmente y de mayor cuantía a derecha. La atelectasia del lóbulo inferior del izquierdo es sutilmente mayor. Las atelectasias parciales en el lóbulo inferior izquierdo se aprecian de similar tamaño. No han aparecido focos de condensación. Ya no se aprecia el nódulo sólido de 5 mm en segmento anterior del lóbulo superior derecho. El resto de los nódulos no presenta cambios. Ha aumentado levemente el derrame pleural a izquierda, siendo aún laminar bilateralmente. No se identifican linfonodos mediastínicos mayores de 10 mm. Corazón de tamaño normal. Catéter venoso central periférico derecho sin cambios. Se ha retirado el catéter venoso central yugular izquierdo, identificándose defecto de llene en el tronco venoso braquiocefálico y en vena yugular, que corresponde a un trombo. Se ha retirado catéter de hemodiálisis. Disminución de calibre de la vena yugular interna derecha. El catéter venoso derecho presenta un pequeño trombo adherido a la altura de la vena cava superior proximal. Cambios post quirúrgicos de esternotomía media con suturas metálicas, continuas. Ya no se parecía la pequeña colección sobre el aspecto superior del manubrio esternal. Sonda enteral con extremo distal infradiafragmático.

Impresión:
Leve aumento del neumotórax, actualmente bilateral y mayor a derecha. Aumento sutil de la atelectasia izquierda, con aumento del derrame pleural ipsilateral. Atelectasias parciales del lóbulo inferior derecho estables. Resolución del nódulo del segmento anterior derecho. Resolución de la colección sobre el manubrio esternal. Trombos en vena yugular izquierda y tronco venoso braquiocefálico. Pequeño trombo adherido al catéter venoso.